Informe de TC de tórax

Hallazgos:
Vía aérea principal permeable. Leve dilatación bronquial cilíndrica en los lóbulos inferiores. Nódulos pulmonares bilaterales de distribución aleatoria, de distintos tamaños, mayores en los lóbulos inferiores, algunos con tenue halo en vidrio esmerilado, el de mayor tamaño mide 17 mm, ubicado el segmento basal posterior del lóbulo inferior izquierdo. Bandas parenquimatosas densas bibasales. No se observa focos de condensación ni derrame pleural. Grandes vasos mediastínicos permeables, calcificaciones parietales aórticas y en troncos supraaórticos, con disminución de aproximadamente un 50% del origen de la arteria subclavia izquierda proximal. Corazón de tamaño normal. Calcificaciones en el anillo mitral. No se observa derrame pericárdico. Adenopatías prevascular y paratraqueal inferior derechas de hasta 11 mm. Sin lesiones óseas de carácter agresivo.

Impresión:
Nódulos pulmonares bilaterales compatibles con implantes secundarios. Adenopatías mediastínicas derechas. Ateromatosis aórtica y de troncos supraaórticos. Bronquiectasias bibasales.